Descripción de hallazgos:
En el segmento basal lateral izquierdo se aprecia escasa ocupación del espacio aéreo, bandas parenquimatosas cicatriciales y un derrame marginal. Las arterias subsegmentarias relacionadas son parcialmente evaluables, sin embargo impresionan de menor densidad que las arterias adyacentes de otros segmentos, lo que sugiere la presencia de trombos. Árbol traqueo bronquial principal permeable. No se observan linfonodos mediastínicos aumentados de tamaño. Corazón de tamaño normal. Pericardio sin alteraciones. Grandes vasos mediastínicos de trayecto y calibre normales, permeables, en particular el tronco de la arteria pulmonar y sus ramas no presentan defectos de llene compatibles con trombos. No se observa derrame pleural. Esqueleto torácico sin alteraciones.

Impresión diagnóstica:
Opacidad parenquimatosa periférica basal lateral izquierda, que con mayor probabilidad corresponde a secuelas de un infarto pulmonar.